Informe de TC de tórax

Hallazgos:
Signos de lobectomía inferior derecha Árbol traqueo bronquial principal permeable. Grandes vasos mediastínicos de trayecto y calibre normal. No se observan imágenes de condensación. Pequeño nódulo calcificado de 2 mm en el segmento anterior del lóbulo superior derecho. Clips quirúrgicos en el origen del bronquio lobar derecho. No se observa derrame pleural. No se observan linfonodos mediastínicos aumentados de tamaño. Corazón de tamaño normal. Placas de ateromas calcificadas aórticas y coronarias.

Impresión:
Lobectomía inferior derecha. Ateromatosis cálcica aórtica y coronaria.